Descripción de hallazgos:
Árbol traqueo-bronquial principal permeable, levemente engrosamiento difuso de las paredes bronquiales y algunas bronquiectasias cilíndricas, sin cambios. Pulmones sin imágenes de condensación. Nódulos pulmonares bilaterales de similares características y estables en tamaño, ubicados en LSD, LM y LII (imágenes 78, 87, 94, 157, 211 y 218). No han aparecido otros nódulos. Moderado a severo enfisema pulmonar centrolobulillar y paraseptal bilateral. Superficies pleurales y pericardio sin alteraciones. Corazón de tamaño normal. Grandes vasos mediastínicos de trayecto y calibre normales. Ateromatosis calcificada aortocoronaria, sin cambios. No se observa linfonodos mediastínicos aumentados de tamaño. Linfonodos hiliares derechos de hasta 9 mm, sin cambios. Esqueleto óseo sin lesiones destructivas ni infiltrativas evidentes. Ascenso de la anastomosis esófago - enteral hacia el tórax, amplia. Reservorio quimioterapia pectoral izquierdo, con catéter con extremo distal en vena innominada, sin cambios de posición.

Impresión diagnóstica:
Nódulos pulmonares inespecíficos, sin cambios. Enfisema pulmonar, de similar magnitud. Resto sin cambios significativos.